Hallazgos: Árbol traqueo bronquial principal permeable. Oclusión por tapón mucoso de bronquio lobar superior derecho. Neumotórax derecho de leve cuantía. Focos de condensación asociados a disminución de volumen, comprometiendo lóbulo inferior y segmento posterior del lóbulo superior a derecha y un pequeño foco periférico de condensación basal lateral del lóbulo inferior izquierdo. Tenues opacidades en vidrio esmerilado en lóbulo superior izquierdo. Mínimo derrame pleural bilateral. Aorta, arteria pulmonar de calibre conservado. Corazón de tamaño normal. No hay alteraciones pericárdicas. Vía venosa derecha con extremo distal en aurícula derecha. Sonda enteral por esófago torácico, extremo distal dirigido al abdomen.
Impresión: Neumotórax derecho. Focos de condensación que predominan en el campo pulmonar derecho, asociado a disminución de volumen, oclusión por tapón mucoso del bronquio lobar superior derecho. Leve derrame pleural bilateral.